TC de tórax
Hallazgos: Tráquea y bronquios permeables. Leves cambios cicatriciales en el lóbulo superior derecho con disminución de volumen del segmento posterior y anterior. Dilatación bronquial cilíndrica bilateral en ambas regiones basales, algo más destacado en los segmentos basales del lóbulo inferior izquierdo. No se observan focos de condensación ni nódulos pulmonares sospechosos. No se observa derrame pleural. Grandes vasos de trayecto y calibre conservado. Placas de ateroma calcificada en la pared aórtica y en arterias coronarias. Corazón de tamaño normal. Pericardio levemente engrosado. Linfonodos hiliares y mediastínicos normales. Esófago torácico de calibre y grosor normal, sin evidentes engrosamientos parietales.
Impresión diagnóstica: Cambios cicatriciales en el lóbulo superior derecho. Bronquiectasias cilíndricas bilaterales. Ateroesclerosis aórtica y coronaria.